Tomografía computada de tórax
Antecedentes: Disnea.
Descripción de hallazgos: Atelectasia de gran parte el lóbulo inferior derecho y parcial del lóbulo medio, asociado a broncograma mucoso. Los bronquios para ambos lóbulos se observan ocupados por secreciones, sin evidentes imágenes nodulares sólidas en su interior. Linfonodos paraesofágico e hiliar derecho levemente prominentes, menores de 10 mm. El resto de linfonodos hiliares y mediastínicos no presentan alteraciones. En el resto del parénquima no se observan focos de condensación o nódulos sospechosos. Enfisema centrolobulillar y paraseptal mayor en la regiones superiores. No se observa derrame pleural. Aorta torácica de trayecto y calibre conservado. Tronco de arteria pulmonar aumentada de calibre, mide 31 mm. Corazón de tamaño normal. Calcificaciones parietales en arterias coronarias. No se identifican lesiones óseas.
Impresión: Atelectasia obstructiva de el lóbulo medio y lóbulo inferior derecho, con ocupación bronquial por secreciones, sin evidente lesiones sólidas endoluminales. Enfisema pulmonar. Aumento calibre del tronco de la arteria pulmonar.